Informe de TC de tórax
Hallazgos: Árbol tráqueo-bronquial principal permeable. Vasos mediastínicos sin alteraciones. El árbol tráqueo-bronquial principal se observa permeable. En mediastino anterior se observa remanente tímico de distribución algo asimétrica y contorno lobulado (lóbulo izquierdo). No se observa derrame pleural. Cámaras cardíacas de tamaño normal.